Tomografía computada de tórax
Descripción de hallazgos: Se logra adecuado contraste a nivel de arteria pulmonar y ramas segmentarias. No se observa defectos de llene sugerentes de trombos de tipo agudo ni crónico. Dilatación de la arteria pulmonar de hasta 35 mm. Aumento del diámetro de las cavidades derechas y leve aplanamiento del tabique interventricular. Aorta torácica presenta calibre y trayecto conservado, con algunas placas ateromatosas cálcicas. No se identifica dilatación de las arterias bronquiales. Árbol tráqueo-bronquial principal permeable. Pulmones bien insuflados, sin imágenes de condensación ni nódulos. Bandas atelectásicas bibasales. No se observa derrame pleural. No se observa linfonodos mediastínicos aumentados de tamaño. Esqueleto sin lesiones traumáticas ni destructivas. Pequeña hernia hiatal por deslizamiento.
Impresión diagnóstica: Examen sin evidencias de tromboembolismo pulmonar. Aumento del calibre de la arteria pulmonar y de las cavidades derechas sugerente de hipertensión pulmonar. Hernia hiatal. Ateromatosis aórtica.